TC de tórax
Descripción de hallazgos: Vía aérea principal permeable. No se observa focos de condensación. Nódulo sólido de 6 mm de diámetro en el segmento superior del lóbulo inferior derecho (imagen 131). Opacidad nodular de vidrio esmerilado de 5 mm de diámetro en el segmento apical del lóbulo superior derecho (imagen 29). Superficies pleurales y pericardio sin alteraciones. Grandes vasos mediastínicos de trayecto y calibre normales. El tronco de la arteria pulmonar mide 26 mm. Placas de ateroma calcificadas en el arco aórtico y raíz de la subclavia izquierda. Silueta cardíaca de tamaño normal. Calcificaciones en arterias coronarias. No se observa adenopatías mediastínicas. Espondilosis de la columna dorsal. No se observa lesiones óseas traumáticas ni infiltrativas.
Impresión diagnóstica: Nódulos pulmonares bilaterales de naturaleza indeterminada. Ateromatosis aórtica y coronaria.